Hallazgos: Árbol traqueo-bronquial principal permeable. No se observa focos de condensación. Nódulo de 11 mm con halo en vidrio esmerilado en el segmento anterior de lóbulo superior izquierdo (imagen 71). Superficies pleurales y del pericardio sin alteraciones. Corazón de tamaño normal. Ateromatosis coronaria. Grandes vasos mediastínicos de calibre conservado. Pequeña placa ateromatosa calcificada en el tronco arterioso braquiocefálico. No se observan linfonodos mediastínicos mayores de 10 mm. En el esqueleto torácico no se observan lesiones traumáticas ni destructivas. Cambios degenerativos dorsolumbares.
Impresión: Nódulo en el lóbulo superior izquierda de aspecto inflamatorio- Infeccioso. Considerar aspergilosis en el diagnóstico etiológico